Tomografía computada de tórax

Descripción de hallazgos:
Vía aérea principal permeable. No se observan nódulos pulmonares mayores de 4 mm. Opacidades en vidrio esmerilado y de relleno alveolar bilaterales de distribución en parche, que comprometen la periferia de los segmentos lateral del lóbulo medio, basal anterior y basal posterior del lóbulo inferior derecho y basal anteromedial y basal posterior del lóbulo inferior izquierdo. No se observa derrame pleural. Grandes vasos del mediastino de trayecto y calibre normal. Escasas calcificaciones parietales aórticas. Corazón de tamaño normal. Calcificaciones en arterias coronarias. Linfonodos mediastínicos de tamaño normal. Tiroides de parénquima heterogéneo, con algunos nódulos hipodensos. Esqueleto torácico sin lesiones destructivas.

Impresión:
Opacidades en vidrio esmerilado y de relleno alveolar pulmonares bilaterales según lo descrito, que pudieran ser de origen inflamatorio. Se sugiere controlar. Ateromatosis aórtica y coronaria. Nódulos tiorideos.